Descripción de hallazgos: Examen técnicamente adecuado, con contraste óptimo a nivel de arteria pulmonar y ramas principales. Defectos de llene y dilatación de ramas arteriales pulmonares segmentarias y subsegmentarias de los lóbulos inferior y superior derechos, compatible con trombos. Arteria pulmonar a nivel de la bifurcación de calibre normal, mide 22 mm. Cámaras cardiacas de tamaño normal, sin desviación septal. Relación VD/VI menor a 1. Aorta de calibre normal. Linfonodos paratraqueales inferiores bilaterales, subaórticos, prevasculares, subcarinales, paraaórticos derechos e hiliares izquierdos aumentados de tamaño hasta 15 mm en la región subcarinal. Vía aérea principal permeable. Persisten múltiples lesiones nodulares y focos de condensación bilaterales, sin variaciones significativas respecto a estudio previo. Disminución de volumen del lóbulo inferior izquierdo Leve derrame pleural derecho e hidroneumotórax leve a izquierda. Persisten engrosamientos pleurales nodulares. Lesión lítica con componente de partes blandas en 5to arco costal posterior derecho. Signos de hepatectomía parcial derecha y lesión focal hipodensa hepática sin cambios. Adenopatías en hilio hepático. Aerobilia ya observada en exámenes previos y dilatación de la vía biliar extrahepática.
Impresión: Tromboembolismo pulmonar segmentario derecho de aspecto reciente, sin signos de sobrecarga ventricular. Enfermedad pulmonar multifocal sugerente de compromiso metastásico. Adenopatías mediastínicas e hiliares izquierdas sin cambios. Leve hidroneumotórax izquierdo y leve derrame pleural derecho. Lesión lítica costal derecha de aspecto secundario.